Tomografía computada de tórax
Descripción de hallazgos: Examen técnicamente adecuado, con buena opacificación de la arteria pulmonar y sus ramas. Defecto de llene endoluminal, de contenido hipodenso, de disposición central, compatible con trombos, en ambas arterias pulmonares, asociada a dilatación de estas. Tronco de la arteria pulmonar de 35 mm de diámetro. Cámaras cardiacas de tamaño conservado, con relación VD/VI < 1. Se identifica arco aórtico derecho. Como variante anatómica, origen independiente del arco aórtico de la arteria carótida común y subclavias derechas. Subclavia izquierda aberrante como variantes anatómica. No se observa linfonodos mediastínicos aumentados de tamaño. Superficies pleurales y pericardio sin alteraciones. Árbol traqueo-bronquial principal permeable. Pulmones adecuadamente insuflados, sin imágenes de condensación ni nódulos. Esqueleto torácico sin lesiones. Atelectasia subsegmentaria basal derecha No se observa imágenes de condensación ni nódulos mayores a 6 mm. Esqueleto torácico sin lesiones traumáticas ni infiltrativas. Clips quirúrgicos en lecho vesicular.
Impresión: Tromboembolismo pulmonar bilateral en arterias pulmonares principales, lobares y segmentarias. No se observan signos de sobrecarga a derecha. Leve a moderada dilatación de la arteria pulmonar Arco aórtico derecho.